TOMOGRAFÍA COMPUTADA DE TÓRAX

HALLAZGOS:
Árbol tráqueo-bronquial principal permeable. Grandes vasos mediastínicos de trayecto y calibre normal. Calcificaciones parietales aórtica y coronarias. Pulmones bien insuflados con engrosamiento de septos interlobulillares, y opacidades parcheadas en vidrio esmerilado bilateral difusa. No se observa áreas de panalización, ni bronquiectasias. Nódulos calcificados de aspecto benigno. No se observa derrame pleural. Linfonodos mediastínicos de tamaño normal, algunos calcificados. Corazón de tamaño normal. Bocio difuso con algunas imágenes hipodensas mal delimitadas y un nódulo calcificado.

IMPRESIÓN:
Los hallazgos descritos en parénquima pulmonar son sugerentes de edema pulmonar, el diagnostico diferencial incluye linfangitis carcinomatosa. Correlacionar con cuadro clínico y exámenes complementarios. Bocio difuso. Se sugiere estudio dirigido.